TC de tórax
Antecedentes clínicos: Etapificación de CA testicular.
Hallazgos: Tráquea y bronquios permeables, de calibre conservado. Parénquima pulmonar sin focos de condensación ni nódulos sospechosos. Superficies pleurales normales, sin engrosamientos o derrame. Aorta y arteria pulmonar de calibre conservado. Corazón de tamaño normal. No se observan adenopatías hiliares o mediastínicas. Estructura ósea sin lesiones destructivas o infiltrativas.
Impresión: Examen sin hallazgos sugerentes de diseminación en el tórax.